Informe de TC de tórax

Hallazgos:
Examen limitado por artefacto de movimiento. No se observan defectos de llene en el árbol arterial pulmonar compatibles con trombos. Tronco de la arteria pulmonar de 24 mm de diámetro. Cámaras cardiacas de tamaño conservado, con relación VD/VI < 1. Grandes vasos mediastínicos sin alteraciones. Catéter yugular derecho con su extremo en la vena cava superior. No se observan linfonodos mediastínicos aumentados de tamaño. Neumotórax izquierdo moderado a severo, con desplazamiento de las estructuras mediastínicas. Leve derrame pleural bilateral, mayor a derecha. Tubo traqueal con su extremo a 37 mm de la carina Secreciones traqueales. Bronquio intermedio ocupado por densidad de partes blandas que podría corresponder a secreciones. Opacidad de relleno alveolar asociado a nódulos centrolobulillares en vidrio esmerilado y broncograma aéreo que compromete todo el lóbulo medio y gran parte del lóbulo inferior derecho compatible con focos de condensación. Esqueleto torácico sin lesiones traumáticas ni infiltrativas evidentes. Sonda con su extremo en el antro gástrico.

Impresión diagnóstica:
Examen sin evidencias de tromboembolismo pulmonar. Neumotórax izquierdo moderado a severo. Condensación del lóbulo medio y gran parte del lóbulo inferior derecho, de aspecto inflamatorio-infeccioso. Leve derrame pleural bilateral, mayor a derecha. Nota: se avisa a médicos tratantes los hallazgos descritos.